Hallazgos: Vía aérea principal permeable. No se observa imágenes de condensación. Nódulo subpleural de 2 mm en segmento lateral del lóbulo medio. Imagen quística de 8 mm en el vértice del pulmón derecho. No se observa derrame pleural ni neumotórax. Grandes vasos mediastínicos de calibre y trayecto normales, con algunas placas de ateroma parietales parcialmente calcificadas aórticas. Corazón de tamaño normal. No se observa linfonodos mediastínicos mayores de 10 mm.
Impresión diagnóstica: Pequeño nódulo subpleural del lóbulo medio de naturaleza indeterminada. Ateromatosis cálcica aórtica.